TC DE TÓRAX
HALLAZGOS: Tráquea y bronquios principales permeables. Secreciones en la tráquea. Condensación y disminución de volumen de ambos lóbulos inferiores, especialmente en segmentos posteriores, que se asocian a moderado derrame pleural bilateral. En ambos lóbulos superiores se observan opacidades en vidrio esmerilado, de distribución preferentemente peribronquial. No se observa engrosamiento septal. Grandes vasos de configuración y calibre normal. Ateromatosis aórtica de arterias coronarias. Corazón de tamaño conservado. Linfonodo mediastínico superior adyacente a la tráquea aumentado de tamaño, de 1 cm de diámetro. Vía venosa con extremo en vena cava superior. Glándulas suprarrenales normales.
IMPRESIÓN: Moderado derrame pleural bilateral asociado a condensación y disminución de volumen en los lóbulos inferiores asociado a este derrame. Las opacidades en vidrio esmerilado descritas son inespecíficas y pudieran corresponder a un compromiso infeccioso o edema pulmonar. Ateromatosis aórtica y de arterias coronarias.